Informe de TC de tórax
Descripción de hallazgos: Tráquea y bronquios principales permeables. Engrosamiento de las paredes bronquiales difuso. Enfisema paraseptal leve y centroacinar moderado, mayor a derecha. Opacidades en vidrio esmerilado y reticulares subpleurales en el pulmón derecho. Tenues densidades centrolobulillares micronodulares en vidrio esmerilado periféricas en los lóbulos superiores. Engrosamiento pleuroparenquimatoso en los lóbulos superiores, a derecha asociado a algunas bronquiolectasias por tracción. No se observa focos de condensación ni nódulos pulmonares de morfología sospechosa. Aumento del derrame pleural izquierdo, de cuantía leve, determina atelectasia del segmento posterior del LII. Adenopatía paratraqueal inferior derecha de 13 mm, sin cambios significativos. Corazón de tamaño normal. Sin derrame pericárdico. Calcificaciones parietales de los vasos coronarios. Grandes vasos mediastínicos de trayecto y calibre normal. Ateromatosis calcificada de aorta y vasos supraaórticos. Fracturas por aplastamiento de cuerpos vertebrales dorsales 3-5-6-12, con leve pérdida del alineamiento del muro posterior vertebral. Fracturas costales anteriores derechas del 5º al 8º arcos, del cuarto al octavo arco costales anterolaterales izquierdos y del 8vo al 11mo arcos posteriores izquierdos, algunas impactadas, con signos de consolidación en evolución. Costilla cervical bilateral, como variante anatómica. Nódulos renales bilaterales hipodensos que pueden corresponder a quistes.
Impresión diagnóstica: Enfisema pulmonar y signos sugerentes de enfermedad pulmonar asociada a tabaco. Leve derrame pleural izquierdo, de leve mayor cuantía. Adenopatía paratraqueal inferior derecha. Fracturas costales bilaterales y fracturas vertebrales dorsales. Ateromatosis aortocoronaria.